TC de tórax

Hallazgos:
Examen técnicamente adecuado, con opacificación apropiada de la arteria pulmonar y sus ramas. No se observan defectos de llenado en la circulación arterial pulmonar compatibles con trombos. Tronco de la arteria pulmonar mide 24 mm de diámetro. Cámaras cardiacas de tamaño conservado, con relación VD/VI < 1. Leve derrame pericárdico. Aorta de calibre normal. Pulmones hipoinsuflados, con atelectasia del lóbulo medio y atelectasias subsegmentarias en todos los demás lóbulos. Nódulo sólido de 17 mm en el segmento posterior del LSD, que oblitera un bronquio subsegmentario, determinando atelectasia hacia distal. Nódulos de 5 y 3 mm en la língula (imágenes 178 y 200). Nódulo parcialmente calcificado de 5 mm en el segmento anterior del LSD, posiblemente benigno. Derrame pleural derecho de leve cuantía. Adenopatía epipericárdica de 6 mm. No se observan otros linfonodos aumentados de tamaño. Esqueleto torácico sin lesiones de aspecto agresivo. Cambios degenerativos de la columna dorsal.

Impresión diagnóstica:
Examen sin evidencias de tromboembolismo pulmonar. Nódulos pulmonares bilaterales, el mayor de ellos de 17 mm en el LSD, probablemente de origen secundario. Derrame pleural derecho y pericárdico de leve cuantía. Pulmones hipoinsuflados con atelectasia del LM y atelectasias subsegmentarias de los demás lóbulos.